TC DE TÓRAX
HALLAZGOS: Traquea y bronquios principales permeables. Campos pulmonares bien expandidos. No hay condensaciones. Se observa derrame pleural de moderada cuantía en forma bilateral. Corazón de tamaño aumentado de tamaño. Derrame pericardio de leve cuantia. Arteria pulmonar aumentada de calibre mide 3,3 cm de diámetro en el tronco. Defectos de llene en ramas de segmentos superior, basal anterior y basal lateral del lóbulo inferior derecho. Aorta alongada con calcificaciones en su cayado. Reflujo hacia las venas suprahepáticas en fase arterial.
IMPRESIÓN: Tromboembolismo pulmonar en ramas de lóbulo inferior derecho. Derrame pleural bilateral de moderada cuantía asociado a cardiomegalia y aumento de calibre de la arteria pulmonar. Signos de insuficiencia cardiaca.